HALLAZGOS: Tubo de traqueostomía permeable, bien posicionado, a 41 mm de la carina. Tráquea y bronquios principales permeables, con leve engrosamiento de las paredes y algunas secreciones en el lumen. Múltiples focos de condensación parcheados peribroncovasculares y periférico bilaterales, de predominio en el LID y LSD. También se identifica nódulos centrolobulillares bilaterales, varios con distribución en árbol en brote. Superficies pleurales y pericardio sin alteraciones. Corazón de tamaño normal. Grandes vasos mediastínicos de trayecto y calibre normales. No se observa linfonodos mediastínicos mayores de 10 mm de diámetro menor. Gas en el mediastino anterior y algunas burbujas de gas periesofágicas. Enfisema de partes blandas cervicales bajas y en el tejido subcutáneo del aspecto anterior del tercio superior del tórax. Esqueleto torácico sin lesiones traumáticas ni destructivas evidentes. Colelitiasis.
IMPRESIÓN DIAGNÓSTICA: Neumonía multifocal y signos de bronquiolitis infecciosa bilateral. Neumomediastino. Colelitiasis.